TC DE TÓRAX

HALLAZGOS:
Respecto a examen previo persiste un defecto de llene que ocupa gran parte de la orejuela izquierda y se continua hacia la aurícula izquierda, alcanzando el plano aurícula-ventricular, sin sobrepasarlo. La lesión en la actualidad mide 2.7 cm de diámetro mayor, lo que constituye una significativa disminución de tamaño respecto al estudio previo, en esta exploración no se objetiva realce significativo de la lesión la cual tiene una densidad espontánea cercana a 30 UH. La lesión descrita no compromete los ostium de las venas pulmonares. No se observa evidencia de otras lesiones ni trombos intracavitarios. Hay una colección líquida laminar de aproximadamente 1 cm de espesor adyacente al surco aurículo ventricular izquierdo, de aspecto post quirúrgico. Discreto aumento de la densidad del tejido adiposo mediastínico, compatible con el antecedente quirúrgico. No observo adenopatías mediastínicas. Aorta y arteria pulmonar de calibre normal. Electrodo de estimulación en el área epicárdica anterior. Tráquea y bronquios principales permeables. Pequeño nódulo pulmonar no calcificado, de aproximadamente 2 mm en el segmento basal posterior del lóbulo inferior izquierdo. Opacidad lineal de base pleural, de aspecto benigno en el seno costofrénico posterior derecho, pequeño foco de condensación periférico en el segmento basal posterior del lóbulo inferior derecho. No observo derrame pleural. Cerclaje de alambre esternal. No observo alteraciones del esqueleto visible en este examen. Leve enfisema subcutáneo de la pared torácica izquierda. No observo neumotórax. Cabe consignar que respecto a control previo han regresado completamente los signos de edema pulmonar.

IMPRESIÓN DIAGNÓSTICA:
Control de lesión tumoral de la aurícula izquierda operada. Persiste un defecto de llene de la orejuela, si bien ha disminuido significativamente de tamaño respecto a control prequirúrgico. Pequeño nódulo pulmonar de naturaleza indeterminada.